INFORME DE TC DE TÓRAX

DESCRIPCIÓN DE HALLAZGOS:
Se logra adecuado contraste a nivel de arteria pulmonar y ramas principales. No se observan defectos de llene sugerentes de trombos en ramas principales. El examen no es diagnóstico para las ramas segmentarias de los lóbulos inferiores, por artefacto de movimiento a derecha y por presencia de cámara gástrica a izquierda. Arteria pulmonar de calibre normal a nivel de la bifurcación. Cámaras cardiacas de tamaño normal, sin desviación de septo y con relación VD/VI menor a 1. Árbol tráqueo-bronquial principal permeable. Grandes vasos mediastínicos de trayecto y calibre normal. Pulmones bien insuflados, condensaciones-atelectásicas bibasales de predominio a izquierda, con presencia de ascenso de estómago con contenido líquido. Opacidades lobulillares mitad superior del pulmón izquierdo, que puede estar en contexto de patología infecciosa. Leve derrame pleural laminar a izquierda. No se observa linfonodos mediastínicos aumentados de tamaño. Dilatación de la vía biliar intra y extrahepática, sin factor obstructivo evidente.

IMPRESIÓN:
Examen negativo para tromboembolismo pulmonar en ramas principales. El examen no es diagnóstico para las ramas segmentarias de los lóbulos inferiores. Opacidades lobilillares en pulmón izquierdo que pueden corresponder a patología infecciosa. Dilatación de la vía biliar intra y extra hepática in factor obstructivo evidente.